TC de tórax
Hallazgos: Árbol traqueo-bronquial principal permeable, con algunas secreciones en la tráquea. Engrosamiento difuso de las paredes bronquiales asociado a tapones mucosos. Foco de condensación en el lóbulo medio que compromete los segmentos lateral y medial, con broncograma aéreo, no presente previamente. Condensación en menor magnitud en el segmento lateral del lóbulo inferior derecho. Atelectasia y condensación del segmento lingular inferior del lóbulo superior izquierdo, de leve mayor tamaño. Focos de condensación peribronquiales bilaterales. Han aumentado significativamente los nódulos centrolobulillares con configuración de “árbol en brote” bilaterales, de predominio en las bases, y de mayor magnitud que en examen previo, Nódulo pulmonar cavitado en el segmento apical del lóbulo superior derecho, sin cambios. Superficies pleurales y pericardio sin alteraciones. Corazón de tamaño levemente aumentado. Ateromatosis cálcica de arteria braquiocefálica derecha, subclavia izquierda y aortica leve. Aorta ascendente de 41 mm de diámetro. Adenopatía mediastínicas subaórticas y paratraqueales inferiores de hasta 11 mm en el eje menor. Esqueleto torácico sin lesiones traumáticas ni infiltrativas evidentes.
Impresión: Aparición de focos de condensación bilaterales, mayor en el lóbulo medio. Signos de bronquiolitis infecciosa reactivada. En el diagnóstico etiológico se sugiere descartar una aspergilosis. Nódulo cavitado apical derecho, sin cambios. Adenopatías mediastínicas, posiblemente reactivas. Ateromatosis aortica y de vasos supraaórticos leve. Cardiomegalia.